TC de tórax

Hallazgos:
Examen técnicamente adecuado, con buena opacificación de la arteria pulmonar y sus ramas. No se observa defectos de llene en el árbol arterial pulmonar compatibles con trombos. Tronco de la arteria pulmonar mide 29 mm. Cardiomegalia, con crecimiento de cavidades izquierdas y aurícula derecha, con relación VD/VI menor a 1. Leve cantidad de líquido pericárdico. No se observa adenopatías. Moderado derrame pleural a derecha y leve a izquierda, sin signos de loculación. Árbol traqueo- bronquial permeable. Opacidades hipoventilatorias en ambas bases. Leve enfisema paraseptal lateral, con algunas bulas apicales derechas de hasta 43 mm. Nódulo solido con calcificación periférica de 4 mm en segmento apicoposterior de lóbulo superior izquierdo (imagen 84), de aspecto no agresivo. No se observa nódulos sospechosos. Esqueleto torácico sin lesiones traumáticas ni destructivas. Quiste renal derecho de 36 mm.

Impresión:
Examen sin evidencias de tromboembolía pulmonar. Derrame pleural bilateral mayor a derecha. Cardiomegalia con crecimiento de cavidades izquierdas y aurícula derecha.